TC de tórax
Descripción de hallazgos: Masa pulmonar que compromete gran parte del lóbulo inferior derecho, con áreas hipodensas, se extiende al lumen bronquial, determina amputación de la vena pulmonar inferior y de la rama de la arteria pulmonar para dicho lóbulo, alcanza el mediastino hasta el lumen de la tráquea a nivel de la carina, desplaza el esófago, sin determinarse plano de clivaje adiposo con esta estructura, se asocia a un conglomerado adenopático hiliar ipsilateral y subcarinal, también con áreas hipodensas. La masa contacta la superficie pleural basal, pero el tejido adiposo extrapleural adyacente está preservado. Enfisema pulmonar paraseptal leve. Retículo y bronquiectasias por tracción periféricas de predominio basal, con incipiente focos de panalización. Engrosamiento bronquial difuso, impactaciones mucosas en la vía aérea periférica. Densidades micronodulares centrolobulillares en el lóbulo inferior derecho adyacentes a la masa. Derrame pleural derecho leve. Gran nódulo hipodenso tiroideo izquierdo. Grandes vasos mediastínicos permeables. Extensas calcificaciones parietales aórticas y en troncos supraaórticos. Leve dilatación de arterias bronquiales derechas. Corazón con acentuada dilatación de las aurículas. Calcificaciones coronarias. Stent en arteria coronaria derecha. Leve cantidad líquido pericárdico en receso anterosuperior. Adenopatía de 5 mm en cadena mamaria interna derecha. Sin lesiones óseas de carácter agresivo. Quiste renal derecho.
Impresión: Masa pulmonar del lóbulo inferior derecho de aspecto neoplásico, con extensión hiliar y mediastínica, según lo descrito. Leve derrame pleural izquierdo. Dilatación biauricular. Leve derrame pericárdico. Ateromatosis aortocoronaria. Nódulo tiroideo izquierdo. Adenopatía mamaria interna derecha.